Hallazgos: Adecuado contraste de la arteria pulmonar y sus ramas, no se observaron trombos. El tronco de la arteria pulmonar de calibre normal, mide 28 mm. Corazón con dilatación de la aurícula izquierda. No se observa derrame pericárdico. Calcificaciones en arterias coronarias. Leve derrame pleural derecho y laminar izquierdo, de discreta mayor cuantía que en examen previo. Placas de ateroma parietales aórticas y en troncos supraaórticos, varias de superficie irregular. Vía aérea principal permeable. Han disminuido los signos de edema pulmonar. No han aparecido focos de condensación ni neumotórax. Leve enfisema pulmonar paraseptal. No se observan nódulos de carácter sospechoso. Sin lesiones óseas de aspecto agresivo. Acuñamiento del cuerpo vertebral T11. Cálculos calcificados en el lumen vesicular.
Impresión diagnóstica: Sin evidencias de tromboembolismo pulmonar. Leve derrame pleural derecho y laminar izquierdo. Disminución de los signos de edema pulmonar. Enfisema pulmonar. Ateromatosis aortocoronaria. Acuñamiento vertebral dorsal bajo. Colelitiasis.